Tomografía computada de tórax
Hallazgos: Vía aérea principal permeable. Nódulo sólido de 9 mm en el lóbulo superior derecho (176 mm3) (Imagen 44). No se identifica otros nódulos mayores de 4 mm. No hay focos de condensación. Superficies pleurales lisas. No hay derrame pleural. Corazón de tamaño normal. Grandes vasos del mediastino de calibre normal. Linfonodos mediastínicos de tamaño normal. Fractura del arco posterior de la undécima costilla izquierda, con formación de algunos puentes óseos reflejando consolidación. No se observa lesiones infiltrativas en el esqueleto torácico.
Impresión: Nódulo sólido del lóbulo superior derecho, se sugiere control en 3 meses, o complementar estudio con PET/CT. Fractura del arco posterior de la undécima costilla izquierda, con signos de consolidación.